Hallazgos:
Tubo traqueal bien situado. Bronquios principales de calibre normal y permeables. Condensación y atelectasia del lóbulo inferior izquierdo casi completa, asociado a leve derrame pleural. Condensación en el segmento superior y posterior del lóbulo inferior derecho. En el resto del parénquima no se observan alteraciones. Calcificaciones parietales aórticas y de arterias coronarias coronarias. Corazón levemente aumentado de tamaño. No se identifican linfonodos hiliares o mediastínicos aumentados de tamaño. Linfonodos calcificados. Sonda enteral avanzada hacia el abdomen. Tiroides disminuida de tamaño y de estructura heterogénea. Importante cantidad de líquido libre intraabdominal.

Impresión:
Condensación en ambos lóbulos inferiores, mayor a izquierda. Leve derrame pleural izquierdo. Ateromatosis aórtica y de arterias coronarias.